Informe de TC de tórax

Hallazgos:
Arbol traqueobronquial principal permeable. No se observan focos de condensación. Se observan algunos fenómenos hipoventilatorios y pequeñas bandas atelectásicas bibasales. Pequeño nódulo de 3 mm en segmento basal lateral del lóbulo inferior izquierdo. No se observa derrame pleural ni neumotórax. No se observan adenopatías mediastínicas. Grandes vasos mediastínicos de calibre conservado. Estructura tortuosa que entra en contacto con vena pulmonar inferior izquierda ¿varice? Corazón de tamaño normal. No se observa derrame pericárdico. Se identifican fracturas de aspecto antiguo de arcos anteriores de 2° y 4° costilla derecha. Se observa una fractura cabalgada de arco anterior de 3° costilla derecha, no identificando elementos de remodelación. Incidentalmente, se observan signos de daño hepático crónico, esplenomegalia y ascitis.

Impresión diagnóstica:
Fractura cabalgada de arco anterior de 3° costilla derecha. Fractura de aspecto antiguo de arco anterior de 2° y 4° costilla derecha. Nódulo pulmonar basal izquierdo de aspecto indeterminado. Posible varice pulmonar izquierda.